Informe de TC de tórax

Hallazgos:
Traquea y bronquios principales permeables. Gran masa infiltrativa pulmonar que compromete los segmentos ápico posterior y anterior del LSI, la que asocia a oclusión de respectivos bronquios segmentarios e invasión de estructuras vasculares centrales. Se extiende hasta el hilio y el mediastino disminuyendo significativamente de calibre las estructuras vasculares vecinas, en particular las ramas de la arteria pulmonar. Esta masa presenta un realce levemente heterogéneo tras la administración de contraste. Engrosamiento septal en el LSI. Estos hallazgos se acompañan de múltiples adenopatías paraaórticas, paratraqueales izquierdas, subcarinales e hiliares izquierdas, las que miden hasta 16 mm, algunas de ellas de centro de menor densidad. También se observan adenopatías cervicales inferiores izquierdas. Pequeños nódulos pulmonares bilaterales de hasta 3 mm bilaterales. Corazón de tamaño normal. Pericardio sin alteraciones. Grandes vasos mediastínicos son de trayecto y calibre normales. No se observa derrame pleural. Esqueleto sin evidencias de lesión ósea destructiva.

Impresión:
Gran masa infiltrativa de aspecto neoplásico en el LSI con compromiso hiliar asociada a adenopatías hiliares y mediastínicas metastásicas. Pequeños nódulos pulmonares bilaterales de naturaleza indeterminada.